TC de tórax

Descripción de hallazgos:
Se observa oclusión parcial del bronquio del lóbulo inferior izquierdo por acumulación de secreciones. También se observa impactación mucosa de algunos bronquios segmentarios del lóbulo inferior. Pequeños focos de condensación y bandas atelectásicas en el lóbulo inferior izquierdo. Pequeño foco de condensación en el segmento lingular inferior. Finas imágenes lineales de aspecto residual en el lóbulo superior derecho. También se observa algunas imágenes lineales de aspecto residual en el segmento medial del lóbulo medio y en el segmento basal anterior del lóbulo inferior derecho. No se observa linfonodos mediastínicos aumentados de tamaño. Abundantes placas calcificadas en las paredes aórticas y en los vasos supraaórticos. Cámaras cardiacas de tamaño normal. Calcificaciones en arterias coronarias. No observo derrame pleural. No observo derrame pericárdico.

Impresión:
Los hallazgos descritos son compatibles con un cuadro infeccioso en lobulo ionferior izquierdo y língula.